Tomografía computada de tórax
Hallazgos: Examen técnicamente adecuado, con buena opacificación de la arteria pulmonar y sus ramas. No se observan defectos de llene en el árbol arterial pulmonar compatibles con trombos. Tronco de la arteria pulmonar de 24 mm de diámetro, de calibre normal. Resto de grandes vasos mediastínicos sin alteraciones. Cámaras cardiacas de tamaño conservado, con relación VD/VI < 1. No se observan linfonodos mediastínicos aumentados de tamaño. Linofonodos hiliares bilaterales que miden hasta 6 mm. Superficies pleurales y pericardio sin alteraciones. Árbol traqueo-bronquial principal permeable. Pequeño traqueocele derecho. Algunos signos de hipoinsuflación. No se observa nódulos pulmonares mayores de 4 mm. Pulmones sin imágenes de condensación. Esqueleto torácico sin lesiones.
Impresión: Examen sin evidencia actual de tromboembolismo pulmonar.